Descripción de hallazgos: Tráquea y bronquios permeables, de calibre normal. Parénquima pulmonar de estructura conservada, sin nódulos ni focos de condensación. Superficies pleurales normales. Grandes vasos de trayecto normal. El tronco de la arteria pulmonar principal mide 30 mm. Corazón de tamaño normal. Linfonodos mediastínicos sin alteraciones. Múltiples lesiones óseas blásticas de similares características que en tomografía previa.
Impresión: Metástasis óseas.